TC de tórax

Hallazgos:
Volúmenes pulmonares conservados. No se observan imágenes de condensación. Pequeño nódulo subpleural de 4 mm ubicado en el segmento basal lateral del lóbulo inferior izquierdo. Se observan también algunos pequeños nódulos derechos de 2 mm aprox. Se observa múltiples placas pleurales calcificadas en la pleura parietal y diafragmática. No hay derrame pleural ni neumotórax. Árbol traqueobronquial principal permeable. Corazón de tamaño normal, sin derrame pericárdico. Grandes vasos del mediastino de calibre normal. No observo linfonodos mediastínicos mayores de 10 mm.

Impresión diagnóstica:
Enfermedad pleural relacionada al asbesto. Nódulo pulmonar izquierdo de naturaleza indeterminada.